TC DE TÓRAX

HALLAZGOS:
Dilatación y extensos defectos de llene que comprometen las venas yugular interna, subclavia y axilar derechas y parcialmente las venas braquiocefálica izquierda y vena cava superior, compatibles con trombos. Marcado desarrollo de circulación colateral venosa en mediastino y pared torácica. Aorta permeable y de calibre conservado. Origen de los troncos supraaórticos, tronco celíaco, arteria mesentérica superior y arterias renales permeables. Tronco de la arteria pulmonar de calibre normal. Corazón aumentado de tamaño, con crecimiento de cavidades derechas. Numerosos linfonodos axilares, cervicales inferiores, supraclaviculares, mediastínicos paratraqueales superiores e inferiores, prevasculares, subcarinales, hilares derechas y retroperitoneales bilaterales aumentados de tamaño hasta 18 mm. Tráquea y bronquios fuentes permeables. Focos de relleno alveolar bilaterales de distribución en parche, que comprometen los lóbulos superiores, lóbulo medio y lóbulos inferiores, principalmente en los segmentos superiores, varios cavitados, asociados a numerosas densidades nodulares centrolobulillares, algunas con distribución en árbol en brote. No se observa derrame pleural ni neumotórax. Catéter venoso yugular derecho con extremo en aurícula derecha.

IMPRESIÓN:
Trombosis venosa profunda yugular interna, subclavia y axilar a derecha, braquiocefálica izquierda y de vena cava superior. Compromiso alveolar multifocal bilateral según lo descrito. Considerar entre los diagnósticos diferenciales etiología tuberculosa con diseminación endobronquial. Adenopatías cervicales, supraclaviculares, axilares, mediastínicas, hiliares y retroperitoneales. Cardiomegalia.